TC de tórax

Antecedentes clínicos:
Neoplasia de colon etapa IV recidivado. Control. Se compara con tomografía de diciembre de 2018.

Hallazgos:
Tráquea y bronquios permeables. Enfisema pulmonar y atelectasia cicatricial en el lóbulo inferior izquierdo sin cambios. Persisten los nódulos pulmonares bilaterales sin cambio de morfología ni tamaño. Ha aparecido un nódulo de 4 mm en la base hemitórax izquierdo (imagen 248), de contornos bien definidos y homogéneo. Superficies pleurales normales. Catéter venoso en tronco venoso braquiocefálico izquierdo Aorta torácica y arteria pulmonar de calibre conservado. Aterosclerosis aórtica. Dilatación de arterias bronquiales izquierdas. Corazón de tamaño normal. Linfonodos hiliares y mediastínicos sin alteraciones. Hernia hiatal. Estructura ósea sin lesiones.

Impresión:
Aparición de un pequeño nódulo basal izquierdo indeterminado. El resto de los nódulos pulmonares sin cambios. Se sugiere controlar.